HALLAZGOS: Árbol traqueo bronquial principal permeable. Persiste ocupación por material con densidad de partes blandas del vértice pulmonar derecho, sin variación significativa respecto a estudio precedente. El nódulo del lóbulo superior izquierdo mide 19 mm (media 20 mm). No se han agregado nuevos nódulos pulmonares. Enfisema pulmonar. Ateromatosis aórtica y de tronco supra aórtico con estenosis leve del origen de carótida común y vertebral izquierda. Corazón de tamaño normal. Derrame pericárdico leve sin variación a estudio previo. Reservorio para quimioterapia en pared torácica superior izquierda, extremo distal de catéter en vena cava superior. No se observa derrame pleural.
IMPRESIÓN: Control de neoplasia pulmonar, leve disminución de tamaño de nódulo de lóbulo superior izquierdo. Persistencia de ocupación del vértice derecho. Persistencia de derrame pericárdico, le leve cuantía, sin variación.